TC de tórax

Hallazgos:
Árbol tráqueo-bronquial principal permeable. Grandes vasos mediastínicos de trayecto y calibre normal. Enfisema centrolobulillar, que predomina en lóbulos superiores. Nódulo 4 mm en segmento basal lateral de LII y otro de 3 mm en el segmento apicoposterior de LSI. Nódulo calcificado de 2 mm en segmento basal medial de LID. No se observa derrame pleural. No se observa linfonodos mediastínicos aumentados de tamaño. Corazón de tamaño normal. Reservorio de quimioterapia con extremo distal de catéter en vena cava superior.

Impresión:
Nódulos pulmonares de naturaleza indeterminada y nódulo pulmonar calcificado benigno, sin cambios significativos respecto a control de febrero del 2012. Enfisema pulmonar